TC DE TÓRAX
HALLAZGOS: Adecuada opacificación del tronco de la arteria pulmonar y sus ramas, sin identificarse defectos de llene compatibles con trombos. Tronco de la arteria pulmonar de 30 mm de diámetro. Aorta y vasos supraaórticos permeables y de calibre normal, con ateromatosis. Corazón de tamaño normal, con relación VD/VI menor a 1. Ateromatosis coronaria. Adenopatías axilares bilaterales de hasta 14 mm a derecha. No se observan linfonodos mediastínicos mayores de 10 mm. No se identifica derrame pleural ni pericárdico. Vía aérea principal permeable. No se observan focos de condensación ni nódulos sospechosos. Opacidades en las regiones posteriores de los lóbulos inferiores, posiblemente hipoventilatorias. No se identifican lesiones óseas de aspecto agresivo. Aumento de la cifosis dorsal y discreto acuñamiento anterior de T5 y T7.
IMPRESIÓN DIAGNÓSTICA: Examen sin evidencia de tromboembolismo pulmonar. Leve dilatación del tronco de la arteria pulmonar. Ateromatosis aortocoronaria y de vasos supraaórticos. Adenopatías axilares bilaterales. Acuñamiento anterior de T5 y T7 que sugieren pequeña fractura.